Hallazgos: Examen técnicamente adecuado con buena opacificación de la arteria pulmonar y sus ramas. No se observa defectos de llenado sugerentes de trombos. Tronco de la arteria pulmonar mide 26 mm. Cámaras cardíacas de tamaño normal. Calcificaciones coronarias. Pericardio fino. Grandes vasos mediastínicos elongados, de calibre normal. Placas de ateroma calcificadas aórticas. Catéter epicutáneo derecho con extremo distal en subclavia derecha. No se observa linfonodos mediastínicos mayores de 10 mm. Derrame pleural bilateral leve. Vía aérea central permeable, con escasas secreciones traqueales superior. Leve desplazamiento de la tráquea superior a derecha por elongación de vasos. Incontables nódulos de distribución centrolobulillar, algunos con morfología en árbol en brote, que comprometen todos los lóbulos pulmonares, en mayor cuantía LSD y LM. Se asocia a la presencia de condensaciones masiformes y nódulos sólidos a derecha, la mayoría cavitados, los de mayor tamaño ubicados en segmento medial del LM de 35 mm y posterior del LSD de 20 mm. Atelectasias subsegmentarias en ambos lóbulos inferiores. Nódulos tiroideos derechos de hasta 9 mm. Fracturas por aplastamiento con importante disminución de altura de cuerpos vertebrales visibles, desde T6 a T10 y T12 a L3, que determinan un marcado aumento de la cifosis dorsal. Fracturas costales bilaterales múltiples, consolidadas y bien alineadas a derecha, y desplazadas y parcialmente consolidadas a izquierda. No se observa lesiones óseas de aspecto agresivo.
Impresión diagnóstica: Sin evidencia de tromboembolismo pulmonar. Hallazgos pulmonares concordantes con infección activa por micobacterias. Considerar TBC como diagnóstico más probable. Leve derrame pleural bilateral. Ateromatosis aortocoronaria. Nódulos tiroideos derechos. Múltiples secuelas de fracturas en cuerpos vertebrales dorsolumbares y costales bilaterales.